Tomografía computada de tórax

Hallazgos:
Tráquea y vía aérea principal permeable. Pulmones hipoinsuflados. Focos de condensación parenquimatosa pulmonar en ambas bases pulmonares, asociado a bandas atelectásicas bibasales. Derrame pleural laminar basal izquierdo. Grandes vasos mediastínicos de configuración habitual. No se identifican linfonodos mediastínicos aumentados de diámetro. Aorta torácica de calibre normal. Arteria pulmonar de calibre normal, mide 2,5 cm. No se identifican defectos de llene en ramas de arteria pulmonar.

Impresión:
Focos de condensación bibasales , que pudiesen corresponder a focos de neumonía.